INFORME DE TC DE TÓRAX

HALLAZGOS:
Árbol traqueo-bronquial principal permeable. No se observa imágenes de condensación ni nódulos. Superficies pleurales y pericardio sin alteraciones. Corazón de tamaño normal. Grandes vasos mediastínicos de calibre normal. Como variante, se observa arteria subclavia derecha aberrante, con trayecto retroesofágico. No se observa linfonodos mediastínicos aumentados de tamaño. Nos e observa lesiones óseas destructivas ni infiltrativas.

IMPRESIÓN:
Examen sin evidencias de diseminación del primario conocido.